Tomografía computada de tórax
Hallazgos: Árbol traqueo-bronquial principal permeable ocupación por material hipodenso del bronquio para el lóbulo inferior derecho, que no era evidente en el estudio previo, existe condensación atelectásica distal. Tubo endotraqueal a 59 mm de la carina. Persisten sin cambios significativos las opacidades en vidrio esmerilado bilaterales perihiliares y los focos de condensación peribroncovasculares en los lóbulos inferiores y en el lóbulo superior izquierdo. Ha aparecido un foco de condensación periférico en el segmento basal lateral del LID. No se identifica nódulos sospechosos. Derrame pleural laminar a derecha. No se observa derrame pleural izquierdo ni neumotórax. Arteria pulmonar de calibre normal, no hay evidencia de tromboembolismo. Grandes vasos mediastínicos de calibre conservado. Dilatación de arterias bronquiales sin cambios. Corazón de tamaño levemente aumentado. Leve aumento de grosor de las paredes del VI. No se observa derrame pericárdico. Resto del estudio no muestra cambios significativos ni nuevos hallazgos de relevancia para consignar..
Impresión: Ocupación del bronquio del lóbulo inferior derecho, en el contexto podría reflejar contenido hemático Focos de condensación y vidrio esmerilado bilaterales compatibles con compromiso inflamatorio - infeccioso pulmonar, de mayor magnitud que estudio previo. Mínimo derrame pleural derecho. Resto sin cambios.